Hallazgos:
Árbol traqueo-bronquial principal permeable. Ha disminuido el compromiso parenquimatoso bilateral de los lóbulos inferiores. Ya no se observa signos de edema pulmonar. Atelectasia pasiva, con bronquios permeables, de los segmentos basales de ambos lóbulos inferiores. Leve derrame pleural bilateral, de mayor cuantía que en examen previo, sin signos de loculación. No se observa derrame pericárdico. Corazón de tamaño normal. Grandes vasos mediastínicos de trayecto y calibre normales. No se observan linfonodos mediastínicos aumentados de tamaño. Esqueleto torácico sin lesiones traumáticas ni infiltrativas evidentes. Dos catéteres centrales a derecha con extremos distales en aurícula derecha. Sonda enteral avanzada al estomago.

Impresión:
Disminución de los signos de edema intersticial y consolidación parenquimatosa pulmonar con respecto a tomografía previa. Aumento de derrame pleural bilateral, con atelectasia pasiva de lóbulos inferiores asociadas.